Informe de TC de tórax

Hallazgos:
Examen técnicamente adecuado, con buena opacificación de la arteria pulmonar y sus ramas. Defecto de llene parcial que forma un ángulo agudo con la pared del vaso en la rama común para los segmentos basales del lóbulo inferior izquierdo, que se extiende hacia la rama subsegmentaria basal posterior del mismo lóbulo, compatibles con trombo agudo. Tronco de la arteria pulmonar de 28 mm de diámetro. Corazón aumentado de tamaño, con cardiomegalia global, con relación VD/VI <1. Calcificación del anillo mitral y esclerosis cálcica de la válvula aórtica. Ateromatosis coronaria. Vasos supra aórticos y aorta torácica de trayecto tortuoso, con ateromatosis. No se observa linfonodos mediastínicos aumentados de tamaño. Derrame pleural bilateral de densidad líquida de mayor cuantía, especialmente a derecha, actualmente moderado a severo. Pericardio sin alteraciones. Árbol traqueobronquial principal permeable, con moderada cantidad de ocupación de partes blandas con algunas burbujas de aire en el segmento inferior de la tráquea, que se extiende hacia el bronquio principal izquierdo, disminuyendo de calibre de su lumen permeable. Aplanamiento de la pared posterior traqueal, en contexto de hipoventilación. Focos de relleno alveolar de distribución peri bronco vascular bilaterales, de mayor extensión que en estudio previo, especialmente en el lóbulo medio y en los segmentos ápico posterior y anterior del lóbulo superior izquierdo. Nódulo tiroideo derecho de 12 mm, sin cambios. En las porciones visibles del abdomen se identifica similar tamaño del nódulo conocido renal izquierda, también se identifican algunos divertículos de colon, no complicados. Estructura ósea visible sin lesiones de aspecto agresivo. Avanzados cambios degenerativos de la columna cervical y moderados a nivel torácico inferior.

Impresión diagnóstica:
Hallazgos compatibles con tromboembolismo pulmonar agudo segmentario izquierdo, sin signos de sobrecarga ventricular derecha. Múltiples focos de condensación peribroncovasculares bilaterales, de mayor extensión que en estudio previo, hallazgos considerados indeterminados para neumonia por COVID -19. Derrame pleural bilateral de mayor cuantía, actualmente moderado a severo. Ocupación de partes blandas con burbujas de aire en la tráquea y bronquio principal izquierdo, sugerentes de secreciones. Cardiomegalia global. Ateromatosis aortocoronaria y de vasos supraaórticos. Esclerosis cálcica de la válvula aórtica y calcificación del anillo mitral. Nódulo tiroideo derecho, sin cambios. Nódulo renal izquierdo conocido, sin variaciones tamaño.